TC de tórax
Descripción de hallazgos: Vía aérea principal permeable. No se observa focos de condensación. Nódulos paracisurales derechos que pueden corresponder a linfonodos intrapulmonares. No se observa nódulos de carácter sospechoso ni derrame pleural. Pequeña calcificación en el tejido adiposo extrapleural basal posterior del lóbulo inferior derecho de 10 mm, inespecífica. Grandes vasos mediastínicos de calibre normal. No se observa calcificación de la aorta ascendente tubular, sólo algunas calcificaciones en raíz aórtica, arco, y aorta descendente. Corazón de tamaño normal. Extensas calcificaciones coronarias. Stent en arteria CD en el tercio distal. No se observa derrame pericárdico. La distancia mínima entre el esternón y el pericardio es de 11 mm. No se observaron adenopatías. Esqueleto torácico sin lesiones de carácter agresivo.
Impresión diagnóstica: Ateromatosis aortocoronaria.